TC de tórax
Hallazgos: Neumomediastino y extensa colección retroesofágica, con contenido denso y burbujas de gas A solicitud del médico tratante se complemento estudio con medio de contraste, evidenciandose extravasación de éste hacia la colección antes mencionada, desde esófago proximal. Esta colección adopta hacia caudal una configuración tubular, por lo que puediera estar contenida parcialmente en la pared esofágica. Importante enfisema discando los planos del cuello. Arbol traqueobronquial principal permeable. Derrame pleural laminar. Bandas atelectásicas basales bilaterales.